Tomografía computada de tórax
Hallazgos: Aorta torácica ascendente y arco aórtico, de calibre normal, sin alteraciones significativas. Imagen de disección que se extiende desde la aorta torácica descendente proximal hasta la aorta abdominal, con origen del flap de disección distal a los troncos supraaórticos. Existe trombosis del lumen falso proximal, observándose comunicado al lumen verdadero a nivel del tercio distal de la aorta descendente. El lumen falso, caudal a la comunicación se observa permeable, dando origen a las arterias renales e insinuándose el rasgo de disección hacia la arteria renal derecha. El diámetro máximo del segmento comprometido por la disección alcanza los 75 mm, observando además un área espontáneamente densa hacia su aspecto más caudal, ya presente en estudio previo. Lumen verdadero permeable en toda su extensión, con leve compresión a nivel torácico medio y distal. Nacen del lumen verdadero el tronco cefálico y la arteria mesentérica superior. Medidas aproximadas de la raíz y aorta torácica: Anillo 20 mm, porción sinusal 32 mm, unión seno tubular 23 mm, aorta ascendente 35 mm, arco aórtico 28 mm, aorta torácica descendente máximo de 75mm, aorta a nivel del diafragma 35 mm. Adecuada emergencia de arterias coronarias. Vasos supraaórticos de configuración habitual, permeables y de calibre normal, sin imágenes de disección ni hematomas. El tronco de la arteria pulmonar mide 26 mm de diámetro. Corazón de tamaño normal. No se observa derrame pleural ni pericárdico. No se identifican adenopatías en mediastino. Árbol traqueobronquial principal permeable. Secreciones mucosas en la tráquea. No se observan focos de condensación ni nódulos pulmonares mayores 5 mm. Bandas atelectásicas subsegmentarias en la base pulmonar izquierda. Esqueleto óseo torácico sin lesiones de aspecto agresivo.
Impresión diagnóstica: Disección de la aorta torácica - abdominal tipo B de Stanford, con trombosis parcial del falso lumen y un área espontáneamente hiperdensa. Diámetro máximo del segmento torácico comprometido de 75 mm.